TC de tórax
Hallazgos: Vía aérea principal permeable, con algunas secreciones en el lumen de la tráquea y bronquios fuentes. Engrosamiento de las paredes de la vía aérea central. Extenso enfisema pulmonar centrolobulillar y paraseptal. No se observa focos de condensación. Se identifica los siguientes nódulos pulmonares: de 5 mm en segmento anterior de lóbulo superior derecho (imagen 95), de 5 mm en segmento anterior de lóbulo superior izquierdo (imagen 54), 5 mm y 8 mm subpleural en segmento basal posterior del lóbulo inferior izquierdo (imágenes 121 y 123). Opacidad pulmonar focal de 9 mm en el segmento posterior de lóbulo superior derecho (imagen 79). Otra pequeñas imágenes nodulares bilaterales menores de 4 mm. Atelectasias subsegmentarias en lóbulo medio y lóbulos inferiores. No se observa derrame pleural. Grandes vasos mediastínicos permeables. El tronco arteria pulmonar mide 31 mm. Calcificaciones parietales aórticas. Dilatación sacular lateral izquierda del arco aórtico. Corazón de tamaño normal. Calcificaciones coronarias. Linfonodos mediastínicos de tamaño normal. Linfonodos hiliares bilaterales de hasta 12 mm en el eje menor. Imagen hipodensa en el lóbulo hepático izquierdo de 13 mm, posiblemente quiste. Pequeños quistes corticales renales bilaterales. Esqueleto torácico sin lesiones destructivas.
Impresión: Nódulos pulmonares bilaterales y opacidad nodular focal derecha de naturaleza indeterminada. Enfisema pulmonar. Adenopatías hiliares. Ateromatosis aortocoronaria y pequeña dilatación sacular del arco aórtico.. Leve aumento de calibre del tronco de la arteria pulmonar.